INFORME DE TC DE TÓRAX

HALLAZGOS:
Se logra adecuado contraste de tronco de arteria pulmonar y sus ramas. No se observan imágenes sugerentes de trombos en su interior. Árbol tráqueo-bronquial principal permeable. Grandes vasos mediastínicos de trayecto y calibre normal. Calcificaciones parietales de la aorta. Pulmones bien insuflados, sin sombras de condensación. Cicatriz en segmento apical del lóbulo superior derecho. Se observan varios quistes pulmonares de paredes finas y regulares, de hasta 3 cm de diámetro en ambos campos pulmonares. Apareció un nódulo de 14 mm en el segmento anterior del lobulo superior derecho, con una pequeña cavidad aerea periferica y otro de 7 mm en segmento lateral basal del lóbulo inferior derecho. Aumentó de tamaño un nódulo de 9 mm en el segmento apical del lóbulo superior derecho. Nódulo de 8 mm de diámetro en segmento apical del lóbulo superior derecho, sin variaciones Nódulo de 11 mm en segmento posterior basal del lóbulo inferior derecho, sin variaciones. Se observa derrame pleural leve a derecha. No se observa linfonodos mediastínicos aumentados de tamaño. Corazón de tamaño normal. Estructura ósea normal

IMPRESIÓN:
Sin evidencias de TEP. Aparición de dos nodulos pulmonares a derecha, posiblemente de origin infeccioso. Derrame pleural derecho laminar. Quistes pulmonares residuales, post aspergillosis pulmonar.